Informe de TC de tórax
Descripción de hallazgos: Arbol traqueobronquial principal permeable. No se observan imágenes de condensación ni nódulos sospechosos en el parénquima pulmonar. Ha desaparecido el nódulo en vidrio esmerilado en el segmento superior del lóbulo inferior derecho descrito en examen previo. Persiste discreto patrón de atenuación en mosaico difuso. Opacidades apicales pleurales bilaterales de aspecto rersidual. Atelectasias subsegmentarias en lóbulo medio derecho y língula. Ha desaparecido el derrame pleural bilateral. Escasa presencia de líquido pericárdico. Tronco de la arteria pulmonar de 29 mm de diámetro, sin cambios. Cámaras cardiacas de tamaño conservado, con relación VD/VI < 1. Grandes vasos mediastínicos de calibre conservado. Placas de ateroma parcialmente calcificadas aórto-coronarias y de vasos supraaórticos. Fracturas del arco anterior de las 5°, 6° y 7° costillas izquierdas, adyacentes a la unión costo-condral, no desplazadas. Incurvación cifo-escoliótica de convexidad derecha de la columna dorsal, asociado a cambios degenerativos. Pequeña hernia hiatal. Quiste hepático de 8 mm, sin cambios.
Impresión: Resolución de la lesión nodular subsólida en lóbulo inferior derecho. Atelectasias subsegmentarias bilaterales. Resto del examen sin variaciones significativas con respecto a examen previo.